HALLAZGOS: Vía aérea principal permeable. Escaso enfisema centrolobulillar y paraseptal en ambos lóbulos superiores, de similar magnitud. Persisten sin cambios significativos los dos nódulos en el segmento anterior del lóbulo superior derecho de 7 y 4 mm (imagen 88), y el nódulo subpleural del segmento basal anterolateral del lóbulo inferior izquierdo de 3 mm (imagen 227). Mamas se observan otros pequeños nódulos no mayores de 12 mm en ambas regiones superiores. Opacidades en vidrio esmerilado de predominio peribroncovascular, en tercio medio e inferior de ambos campos pulmonares, de distribución heterogénea, mayor a derecha, que no se acentúa con espiración. No se observa panal. Estas alteraciones han aumentado al comparar con estudio del año 2015. Superficies pleurales y pericardio sin alteraciones. Corazón de tamaño normal. Grandes vasos mediastínicos de trayecto y calibre normales. El tronco de la arteria pulmonar mide 32 mm. Linfonodos hiliares y paratraqueales bilaterales de hasta 12 mm, sin cambios significativos. Cambios degenerativos de la columna dorsal. Esqueleto torácico sin lesiones infiltrativas.
IMPRESIÓN: Enfermedad pulmonar intersticial con patrón indeterminado, sin signos de fibrosis y con progresión al comparar con estudio previo. Los antecedentes podrían plantear una enfermedad relacionada al tabaco, sin embargo el patrón no es específico de esta condición y podría plantear el diagnóstico diferencial con neumonitis por hipersensibilidad o eventualmente una NSIP. Aumento de calibre de la arteria pulmonar. Pequeños nódulos pulmonares sin cambios. Enfisema pulmonar leve. Adenopatías mediastínicas e hiliares bilaterales inespecíficas, sin cambios.